TC DE TÓRAX

HALLAZGOS:
Árbol tráqueo-bronquial principal permeable. Algunos tapones mucosos en bronquios segmentarios hacia el lóbulo superior izquierdo. Grandes vasos mediastínicos de trayecto y calibre normal. Calcificaciones parietales aórticas. Discreta dilatación sacular del arco aórtico. Enfisema centrolobulillar bilateral moderado. Nódulos y opacidades alveolares poco definidas peribronquiales y peribronquiolares hacia el lóbulo superior derecho y lóbulo medio, asociadas a discretas opacidades en vidrio esmerilado. Nódulo sólido de bordes definidos con una pequeña área en vidrio esmerilado adyacente, que mide 9 mm en el segmento anterior del lóbulo superior derecho (imagen 95). Atelectasias subsegmentarias basales izquierdas. Mínimo derrame pleural izquierdo. No se observa neumotórax. No se observa linfonodos mediastínicos aumentados de tamaño. Corazón de tamaño conservado. Calcificaciones coronarias. Esclerosis cálcica de la válvula aórtica. Leve derrame pericárdico. Fractura de arcos costales desde quinto a séptimo arco costal izquierdo, con rasgo posterior y lateral, algunas desplazadas, con leve aumento de atenuación de las partes blandas perilesionales. Secuelas de fracturas costales derechas. Hernia hiatal con ascenso del fondo gástrico sobre el nivel diafragmático.

IMPRESIÓN DIAGNÓSTICA:
Nódulos y opacidades alveolares peribronquiolares en lóbulo superior derecho y, en menor medida, en el lóbulo medio, que impresionan en contexto inflamatorio-infeccioso. Leve derrame pericárdico. Mínimo derrame pleural izquierdo. Enfisema pulmonar. Fracturas costales izquierdas de aspecto reciente. Ateromatosis aórtica y coronaria. Hernia hiatal por deslizamiento.